HALLAZGOS: Tráquea y bronquios principales de calibre conservado y permeable. Grandes vasos mediastinicos sin alteraciones, salvo algunas placas calcificadas en las paredes aorticas. Cateter de quimioterapia con su extremo distal en vena cava superior. Cavidades cardíacas sin alteraciones. Leve ateromatosis de arterias coronarias. No se observa linfonodos mediastínicos aumentados de tamaño. Pequeño nódulo de 3 mm en el pulmon izquierdo y otro de 2 mm en el pulmón derecho, sin cambios con respecto a examen previo. No se observa condensaciones. No se observa derrame pleural ni neumotórax. En los cortes abdominales superiores se observa un cálculo parcialmente calcificado en vesícula biliar.
IMPRESIÓN: Nódulos pulmonares bilaterales sin cambios respecto a examen previo. Ateromatosis cálcica, aórtica y de arterias coronarias. Colelitiasis.